TOMOGRAFÍA COMPUTADA DE TÓRAX

DESCRIPCIÓN DE HALLAZGOS:
Vía aérea principal permeable, leve engrosamiento difuso de las paredes bronquiales. No se observa condensaciones ni nódulos de carácter sospechoso. No se identifica derrame pleural. Grandes vasos mediastínicos de calibre normal. Calcificaciones parietales en el arco aórtico y senos de Valsalva, así como en los velos de la válvula aórtica. Corazón de tamaño conservado. Calcificaciones coronarias. No se observa derrame pericárdico. No se observaron adenopatías ni lesiones óseas de carácter agresivo. Secuela traumática del cuarto arco costal anterior izquierdo. Distancia mínima del pericardio a la tabla interna del esternón de 8 mm, medido en el cuerpo distal. Nódulo suprarrenal izquierdo de 20 mm sólido.

IMPRESIÓN:
Ateromatosis aortocoronaria. Nódulo suprarrenal izquierdo de naturaleza indeterminada.